Hallazgos:
Árbol traqueo-bronquial principal permeable. No se observa imágenes de condensación. Múltiples nódulos pulmonares bilaterales, sin cambios significativos respecto a examen anterior. El de mayor tamaño mide 8 mm, poligonal, paracisural derecho (imagen 167). No se observan nuevas nódulos en este estudio al comparar con estudio previo. Superficies pleurales y pericardio sin alteraciones. Corazón de tamaño normal. Grandes vasos mediastínicos de trayecto y calibre normales. No se observan linfonodos mediastínicos mayores de 10 mm. Esqueleto torácico sin lesiones traumáticas ni infiltrativas evidentes.

Impresión:
Nódulos pulmonares que han permanecido estables.